Tomografía computada de tórax
Hallazgos: Aorta torácica de calibre y trayecto conservados en todos sus segmentos, alcanza un calibre máximo de 34 mm en la aorta ascendente. No se observan signos de hematoma intramural ni flap de disección. Placas de ateroma hipodensas, algunas parcialmente calcificadas en el arco aórtico y en el origen de la arteria subclavia derecha. Vasos supraaórticos de calibre y trayecto conservados. Tronco de la arteria pulmonar mide 27 mm de diámetro. No se identifican defectos de llene de la arteria pulmonar ni de sus ramas principales sugerentes de trombos. Corazón de tamaño normal. Calcificaciones en vasos coronarios izquierdos. No se observa linfonodos mediastínicos aumentados de tamaño. Pericardio sin alteraciones. No se identifica derrame pleural. Árbol traqueo-bronquial principal permeable. Leve engrosamiento bronquial difuso. Dilatación bronquial aislada en segmento basal lateral del lóbulo inferior derecho. No se observa focos de condensación. Algunas pequeñas opacidades en vidrio esmerilado de predominio periférico en LSD e imágenes quísticas de aspecto enfisematoso. Nódulo de 6 mm en el segmento posterior del LSD (imagen 108). Finas atelectasias subsegmentarias bibasales. Opacidades lineales y vidrio esmerilado de localización subpleural en porciones declives de ambos pulmones posiblemente en contexto de hipoinsuflación por decúbito. Leve enfisema de predominio centroacinar y en lóbulos superiores. Esqueleto torácico sin lesiones de aspecto infiltrativo.
Impresión: Examen sin evidencia de síndrome aórtico agudo. Engrosamiento bronquial difuso y las opacidades en vidrio esmerilado predominante en lóbulo superior derecho pueden estar en contexto de una bronquiolitis respiratoria. Nódulo pulmonar en lóbulo superior derecho, de naturaleza indeterminada. Leve enfisema pulmonar. Ateromatosis aortocoronaria y de vasos supraaórticos.